TC de tórax
Hallazgos: Árbol traqueo-bronquial principal permeable. Múltiples opacidades parenquimatosas en vidrio esmerilado, predominantemente periféricas, bilaterales con algunas áreas en halo reverso y en todos los lóbulos pulmonares, con algunos pequeños focos de consolidación predominantemente en el LII. Leve enfisema paraseptal y trazas de enfisema centrolobulillar. No se observa derrame pleural. Corazón de tamaño normal. Superficie pericárdica sin alteraciones. Grandes vasos mediastínicos de trayecto y calibre conservados. No se observan linfonodos mediastínicos ni axilares aumentados de tamaño. Pequeños linfonodos prevasculares de 7 mm En el esqueleto torácico no se observan lesiones óseas destructivas. Cambios degenerativos en la columna dorsal. Disminución de la densidad hepática en forma difusa. En la vesícula biliar se observa un pequeño cálculo calcificado de 5 mm.
Impresión: Neumonía multifocal, con hallazgos altamente sospechosos de neumonía por COVID 19. Considerar germen oportunista en el diagnóstico diferencial, incluyendo P.jirovecii. Enfisema paraseptal y centrolobulillar Esteatosis hepática. Colecistolitiasis.